INFORME DE TC DE TÓRAX
HALLAZGOS: Campo pulmonar izquierdo de menor volumen, con signos de ascenso hemidiafragmático izquierdo. Cambios post quirúrgicos de recambio valvular tricuspídeo con prótesis biológica. Corazón aumentado de tamaño, presenta marcado crecimiento de cavidades derechas, signos de hipertrofia del VD y diilatación de su tracto de salida. Tronco de la arteria pulmonar de 29mm. Aorta torácica elongada y tortuosa, sin placas ateromatosas significativas. Medidas aproximadas de la raíz aórtica: Anillo 20 mm, porción sinusal 26 x 27 x 25 mm, unión seno tubular 25 mm, aorta ascendente máximo 32 mm, arco aórtico 20 mm, aorta descendente de 18 mm y a nivel del diafragma 16 mm. Pericardio fino, sin derrame. Leve derrame pleural izquierdo. Árbol traqueobronquial principal permeable. No se observan focos de condensación ni nódulos sospechosos. Bandas atelectásicas bilaterales en lóbulo superior derecho, língula y lóbulo medio. No se identifica adenopatías mediastínicas. Esqueleto torácico sin lesiones destructivas. Suturas metálicas de esternotomía.
IMPRESIÓN: Cambios post quirúrgicos de recambio valvular tricuspídeo y en hemidiafragma izquierdo. Cardiomegalia con crecimiento de cavidades derechas, signos de hipertrofia del VD y dilatación de su tracto de salida. Leve dilatación del tronco arterial pulmonar, que puede reflejar signos de hipertensión pulmonar. Derrame pleural izquierdo leve.